Antecedentes:
Neoplasia de esófago irradiado. Control. Se cuenta con tomografía previa para comparar, la última de agosto de 1016.

Hallazgos:
Artefactos de movimiento que limitan parcialmente la evaluación Tráquea y bronquios permeables. Parénquima pulmonar sin focos de condensación ni nódulos sospechosos. Opacidad nodular en el lóbulo inferior izquierdo, sin cambios. No se observa derrame pleural. Aorta torácica y arteria pulmonar de calibre conservado. Vía venosa con extremo distal insinuado en aurícula derecha. Corazón de tamaño normal. No se observan adenopatías mediastínicas o hiliares. Leve dilatación de arterias bronquiales. El esófago cervical y torácico visible no presenta engrosamientos de aspecto patológico. No se observan adenopatías periesofágicas. Linfonodos cervicales inferiores y axilares normales. Estructura ósea sin lesiones destructivas o infiltrativas.

Impresión:
Examen sin hallazgos sugerentes de recidiva o diseminación en el tórax.